Tomografía computada de tórax

Hallazgos:
Tubo endotraqueal en posición adecuada. El compromiso pulmonar ha aumentado significativamente en relación a última tomografía computada, apreciándose extensas áreas de condensación en los lóbulos inferiores, donde antes existía un patrón en vidrio esmerilado y patrón reticular. Persisten también extensas áreas de compromiso en vidrio esmerilado en el resto de los campos pulmonares. En el segmento anterior del lóbulo superior derecho han aparecido dos imágenes quísticas subpleurales con contenido aéreo, una de ellas de 4.8 cm. y la otra de 3 cm. de diámetro. Adyacente a ella se observa pequeñas formaciones quísticas de menor tamaño. En el segmento anterior del lóbulo superior izquierdo también se han desarrollado algunas pequeñas formaciones quísticas, la mayor de ellas de aproximadamente 11 mm. de diámetro. No se observa derrame pleural de gran cuantía. El árbol tráqueo bronquial principal se observa permeable. Derrame pericárdico leve a moderado. El árbol tráqueo bronquial principal se observa permeable. Línea venosa izquierda con su extremo distal en aurícula derecha. Las estructuras vasculares mediastínicas no presentan alteraciones. Tubo endotraqueal en posición adecuada. Arbol tráqueo bronquial principal permeable. Linfonodos mediastínicos discretamente aumentados de tamaño sin cambios.

Impresión diagnóstica:
Los hallazgos son consistentes con infección por Pneumocystis jiroveci. Las formaciones quísticas que han aparecido pueden ser manifestación de esto mismo y/o de barotrauma. El aumento del compromiso de relleno alveolar posiblemente traduce sobreinfección.